Hallazgos: Árbol tráqueo-bronquial principal permeable, con extremo de tubo endotraqueal a 4 cm de la carina. Grandes vasos mediastínicos de trayecto y calibre normal. Se observan múltiples áreas de condensación y de vidrio esmerilado, predominantemente peribronquiales en ambos campos pulmonares, especialmente en lóbulos inferiores, mayor a derecha. En el segmento apicoposterior, hacia superior y medial, de observa una imagen aérea en el parénquima pulmonar de 12mm de diámetro mayor. En el mismo segmento, hacia lateral se evidencia otra imagen aérea parenquimatosa, rodeada de condensación que puede estar en el contexto de una cavitacion. En el segmento basal anterior derecho existe otra imagen de similares caracteristicas. Derrame pleural bilateral leve, mayor a derecha asociado a moderado neumotórax ipsilateral. Adenopatías mediastínicas a nivel de ventana aorto-pulmonar, de hasta 20mm. Sonda enteral con extremo distal en estomago. Corazón de tamaño normal.
Impresión: Múltiples focos de condensación pulmonar, con algunas áreas de cavitación, que pueden estar en el contexto de proceso infeccioso agudo. Estructura cistoídea aérea apical izquierda. Derrame pleural bilateral, mayor a derecha Neumotórax derecho. Adenopatías mediastínicas.